Antecedentes: Ingresa por TIA. COVID (+). Asintomática respiratoria. Hallazgos Árbol traqueobronquial principal permeable. Ascenso de la cúpula frénica derecha. No se observa focos de condensación ni áreas de vidrio esmerilado. Tampoco nódulos pulmonares de aspecto sospechoso. Bandas atelectásicas en língula y lóbulo medio. Superficies pleurales y pericardio sin alteraciones. Leve cardiomegalia, principalmente expensas de la aurícula izquierda. Calcificaciones en los velos de la válvula aórtica y en el anillo mitral. Ateromatosis cálcica coronaria extensa. Tronco pulmonar de 36 mm, dilatado. Resto de grandes vasos mediastínicos de calibre normal y trayecto normal. Ateromatosis en aorta ascendente, cayado, aorta descendente, troncos supraaórticos y porciones visibles de aorta abdominal. No se observan linfonodos mediastínicos aumentados de tamaño, algunos linfonodos mediastínicos derechos calcificados. Espondilosis multisegmentaria dorsal. No se observan lesiones óseas traumáticas ni destructivas. Divertículos en los segmentos visibles del colon, sin signos de complicación.
Impresión diagnóstica: Dilatación de la arteria pulmonar. Extensa ateromatosis aórtica y coronaria. Leve cardiomegalia.